Tomografía computada de tórax

Hallazgos:
Árbol traqueo bronquial principal permeable. Persiste patrón reticular intralobulillar asociado a bronquielectasias por tracción de predominio en los segmentos posteriores de ambas bases, en lóbulo medio y língula, de similar extebsión que en examen previo, con áreas de atenuación en vidrio esmerilado de menor cuantía que en examen previo. Persisten escasos nódulos centrolobulillares en segmento anteromedial del lóbulo superior izquierdo y segmento anterior del lóbulo superior derecho, de similar cuantía que en examen previo. Leve enfisema paraseptal y centrolobulillar de predominio en segmentos posteriores de lóbulos inferiores, sin cambios. Se mantienen las imágenes nodulares descritas en examen previo. Nódulo sólido de 6 mm ubicado en el segmento superior del lóbulo inferior derecho (imagen 99) y nódulo de 6 mm adherido a vasos (imagen 88), en el segmento lateral del lóbulo medio, de aspecto benigno. No han aparecido otros nódulos sospechosos. Superficies pleurales y pericardio sin alteraciones. Grandes vasos mediastínicos de calibre y trayecto normales. Ateromatosis cálcica aórtica y de vasos supra aórticos. Corazón de tamaño normal. Calcificaciones coronarias. Hernia hiatal con ascenso de fondo gástrico. Esqueleto óseo toráxico sin evidencia de lesiones óseas infiltrativas. Elemento de osteosíntesis en la cabeza humeral izquierda. Persisten lesiones hepáticas hipodensas sin cambios con respecto a estudio previo.

Impresión:
Control de enfermedad pulmonar difusa con algunos elementos de fibrosis, con menor compromiso que en estudio previo. Como diagnostico diferencial plantea la posibilidad de DIP o NSIP fibrosa. Escaso enfisema paraseptal y centrolobulillar, sin cambios. Ateromatosis cálcica aorto-coronaria y de vasos supra aórticos. Hernia hiatal. Lesiones hepáticas hipodensas sin cambios.